Tomografía computada de tórax

Hallazgos:
Tubo traqueal bien posicionado a 51 mm de la carina. Atelectasias parciales de los lóbulos inferiores. Engrosamiento liso del intersticio interlobulillar bilateral. Nódulo poligonal de 3 mm (img 132) en el segmento lingular. No se observa nódulos de aspecto sospechoso. Leve derrame pleural bilateral. Pericardio sin alteraciones. Corazón de tamaño normal. Arteria pulmonar aumentada de calibre, mide 31 mm. Aorta de calibre conservado. Catéter venoso central yugular derecho con extremo distal en vena cava superior. No se observa linfonodos mediastínico mayores de 10 mm. Ganglios axilares bilaterales de hasta 13 mm. Sonda enteral avanzada hasta el estomago. Esqueleto torácico sin lesiones traumáticas ni destructivas evidentes. Leve cantidad de líquido libre peritoneal perihepático.

Impresión diagnóstica:
Signos de edema pulmonar. Leve derrame pleural bilateral. Leve aumento de calibre de la arteria pulmonar, inespecífico. Leve ascitis.